Descripción de hallazgos:
Árbol tráqueo-bronquial principal permeable. Pulmones sin imágenes de condensación. Atelectasias subsegmentarias bibasales. Nódulo pulmonar sólido de 6 mm en el segmento anterior del lóbulo superior izquierdo. No se observa derrame pleural. Grandes vasos mediastínicos de trayecto y calibre normal. Corazón de tamaño normal. Calcificaciones en arterias coronarias. No se observa linfonodos mediastínicos, hiliares ni axilares aumentados de tamaño.

Impresión:
Nódulo sólido en LSI de naturaleza indeterminada. Ateromatosis coronaria.